TC de tórax
Descripción de hallazgos: Aorta torácica permeable en todos los segmentos. No hay imágenes de disección, hematoma intramural ni úlcera penetrante. Tampoco cambios inflamatorios perivasculares. Ateromatosis cálcica del cayado aórtico y aorta descendente. Aorta ascendente con dilatación hasta 41 mm. Aorta descendente, a la altura de T9, presenta dilatación hasta 60 x 61 mm, con trombo periférico, de similar extensión y diámetro respecto a estudio previo. No se observa signos de de rotura a este nivel. Resto de aorta descendente presenta un trayecto tortuoso, con ángulo de hasta 75% distal al aneurisma. Orígenes de los troncos supraaórticos, tronco celíaco, arteria mesentérica superior y arterias renales permeables. Tronco de la arteria pulmonar de calibre normal, mide 27 mm de diámetro. Corazón de tamaño normal. Ateromatosis coronaria. Stent en arteria descendente anterior. Linfonodos mediastínicos de tamaño normal. Superficies pleurales y pericardio sin alteraciones. Árbol traqueo-bronquial principal permeable. Engrosamiento difuso de las paredes bronquiales. Pulmones adecuadamente insuflados, sin imágenes de condensación ni nódulos sospechosos. Enfisema pulmonar de predominio paraseptal leve. Fenómenos atelectásicos en parénquima de lóbulo inferior derecho adyacente a aneurisma. Esqueleto torácico sin lesiones infiltrativas. Disminución de altura del cuerpo vertebral L2. Nódulo tiroideo derecho de 18 mm. Quistes renales y hepáticos de aspecto simple. Algunos divertículos en el colon descendente, sin signos de complicación.
Impresión diagnóstica: Estudio sin evidencia de síndrome aórtico agudo. Aneurisma de aorta descendente torácica, sin cambios significativos respecto a estudio previo. Dilatación de aorta ascendente. Ateromatosis cálcica aórtica y coronaria. Enfisema pulmonar. Nódulo tiroideo derecho.